INFORME DE TC DE TÓRAX
HALLAZGOS: Examen técnicamente adecuado, con buena opacificación de la arteria pulmonar y sus ramas. No se observan defectos de llene en el árbol arterial pulmonar compatibles con trombos. Tronco de la arteria pulmonar de 29 mm de diámetro. Cámaras cardiacas de tamaño conservado, con relación VD/VI < 1, con leve dilatación de la región apical del VI. La pared ventricular izquierda presenta adelgazamiento y calcificación de la pared anterior y anteroseptal en sus tercios medio - apical y en el ápex. Extensas calcificaciones en vasos coronarios. Stent en DA. Aorta torácica de calibre normal, presenta moderada calcificación parietal mayor en el arco y aorta descendente. Troncos vasculares supraaórticos tortuosos, con calcificaciones parietales. No se observan linfonodos mediastínicos aumentados de tamaño. Pericardio sin alteraciones. No se observa derrame pleural. Árbol traqueo-bronquial principal permeable. Engrosamiento bronquial difuso. Pulmones sin focos de condensación. Nódulos pulmonares menores de 5 mm, con uno de mayor tamaño de 4 mm apical derecho. Leve retículo subpleural, sin claro gradiente ápico basal, aunque presenta discreto predominio en bases pulmonares y es algo mayor a derecha, asociando opacidades en vidrio esmerilado de similar distribución. No se identifican bronquiectasias ni panal. Leve enfisema centroacinar y paraseptal. Esqueleto torácico sin lesiones agresivas evidentes. Cambios degenerativos en columna dorsal. Lóbulo tiroideo derecho aumentado de tamaño, con pequeño nódulo hipodenso de 6 mm.
IMPRESIÓN: Examen sin evidencias de tromboembolismo pulmonar. Signos de enfermedad pulmonar intersticial inicial, con patrón de probable UIP. Enfisema pulmonar leve. Ateromatosis aórtica y de vasos supraaórticos. Enfermedad ateromatosa de vasos coronarios, con secuelas de infarto antiguo al miocardio y leve dilatación apical ventricular izquierda. Bocio nodular.